TC de tórax
Descripción de hallazgos: Adecuado contraste de la arteria pulmonar y sus ramas. No se observa defectos de llene sugerentes de trombos. Tronco de la arteria pulmonar de calibre normal, mide 28 mm. Corazón de tamaño normal. No se observa derrame pericárdico. Aorta torácica de calibre normal. No se identifica adenopatías. No se observa derrame pleural. Vía aérea principal permeable. No se observa focos de condensación ni nódulos pulmonares de carácter sospechoso. Esqueleto torácico sin lesiones destructivas. Pequeño lipoma adyacente a la vena cava inferior.
Impresión diagnóstica: Sin evidencias de tromboembolismo pulmonar.